HALLAZGOS:
Vía aérea principal permeable. El compromiso pulmonar descrito en examen previo, de predominio basal ha disminuido, actualmente corresponde sólo a vidrio esmerilado de similar distribución, asociado a bronquiectasias y bronquiolectasias por tracción y se han resuelto los focos de condensación. Ha disminuido de densidad el vidrio esmerilado de los lóbulos superiores. No se observa nódulos de morfología sospechosa. Pequeños nódulos calcificados en los lóbulos superiores, benignos. No se observa derrame pleural. Grandes vasos mediastínicos de calibre normal, en particular, el tronco arterial pulmonar mide 28 mm. Corazón de tamaño normal. Leve derrame pericárdico, no presente en estudio previo. Hernia hiatal por deslizamiento. No se observa adenopatías. Glándula tiroides aumentada de tamaño en forma difusa. Esqueleto torácico sin lesiones de carácter agresivo. Calcificación vertebral posterior intrarraquídea dorsolumbar, inespecífica y sin variaciones.

IMPRESIÓN DIAGNÓSTICA:
Disminución del compromiso pulmonar respecto a examen previo, actualmente corresponde a un patrón tipo NSIP fibrosa, con resolución del componente de tipo neumonía organizada. Bocio difuso. Leve derrame pericárdico. Hernia hiatal por deslizamiento.